INFORME DE TC DE TÓRAX
DESCRIPCIÓN DE HALLAZGOS: Vía aérea principal permeable, con algunas secreciones traqueales. Leve enfisema paraseptal. No se observa focos de condensación. No se identifica derrame pleural. Corazón levemente aumentado de tamaño, sin derrame pericárdico. Grandes vasos mediastínicos permeables, de calibre normal. No se observan linfonodos mediastínicos aumentado de tamaño. Esqueleto torácico sin lesiones traumáticas ni destructivas.
IMPRESIÓN: Examen sin signos sugerentes de neumonía. Leve enfisema pulmonar. Cardiomegalia leve.